Informe de TC de tórax
Hallazgos: Traquea y bronquios principales permeables. Pulmones insuflados, sin imágenes de condensación ni nódulos. Mínimo enfisema paraseptal en los vértices pulmonares. Mediastino sin evidencia de masa o adenopatías. Corazón y vasos de calibre normal. Reservorio de quimioterapia en pared torácica superior izquierda con extremo distal de catéter en tronco venoso izquierdo, con la punta aparentemente en situación extravascular.
Impresión diagnóstica: Sin evidencia de diseminación torácica de primario conocido. Reservorio con extremo distal del catéter aparentemente en posición anómala.